TC de tórax
Hallazgos: Vía aérea principal tráqueo bronquial permeables. Persisten nódulos bilaterales visualizados en exámenes previos sin cambios. El mayor de ellos de 9 mm. de diámetro en lóbulo inferior derecho. Superficies pleurales y pericardio sin alteraciones. Corazón de tamaño normal. Grandes vasos mediastínicos de calibre y trayecto normales. El tronco de la arteria pulmonar mide 26 mm. y la aorta ascendente mide 33 mm. No se observan linfonodos mediastínicos mayores a 10 mm. Esqueleto óseo sin lesiones destructivas. Reservorio de QMT en pared torácica izquierda, con el extremo distal a nivel de vena cava superior.
Impresión: Nódulos pulmonares indeterminados, sin cambios respecto a exámenes previos.